TC DE TÓRAX

HALLAZGOS:
Vía aérea principal permeable con engrosamiento de las paredes de ambos bronquios principales y bronquios lobares. Nódulo calcificado de 15 mm en el lóbulo superior derecho. Múltiples nódulos y densidades lineales calcificadas, asociadas a líneas y bandas parenquimatosas retractiles y bronquiectasias por tracción de predominio en lóbulos superiores, también presentes en segmento superior del lóbulo inferior izquierdo y lóbulo medio, y algunas imágenes cálcicas aparentemente bronquiales aisladas en el lóbulo inferior izquierdo. No se observa derrame pericardico. Corazón de tamaño normal. Grandes vasos mediastínicos de trayecto y calibre normales. No se observa linfonodos mediastínicos mayores a 10 mm. Esqueleto torácico sin lesiones destructivas. Hemangioma vertebral a nivel del cuerpo vertebral de T11. Aumento del tamaño de la glándula tiroides, el cual puede ser caracterizado de mejor manera con estudio ecográfico.

IMPRESIÓN DIAGNÓSTICA:
Múltiples nódulos y densidades lineales parenquimatosas pulmonares calcificadas, y otras retráctiles, con aspecto sugerente de secuelas de un proceso granulomatoso p. ej. TBC, el nódulo de mayor tamaño ubicado en lóbulo superior derecho.